TC de tórax
Hallazgos: Examen limitado en interpretación por artefacto de movimiento y escasa distensión pulmonar. Árbol traqueo-bronquial principal permeable. Pulmones poco insuflados, sin imágenes de condensación. Posible engrosamiento septal. Superficies pleurales y pericardio sin alteraciones. Corazón de tamaño aumentado. Ateromatosis de arteria coronaria descendente anterior. Tronco de la arteria pulmonar dilatado, mide 27 mm de diámetro. Asimismo se observa dilatación de las ramas de la arteria pulmonar. Aorta de trayecto y calibre conservado. No se observan linfonodos mediastínicos aumentados de tamaño. Espondilosis dorsal multisegmentaria. Incidentalmente se observan nódulos tiroideos bilaterales de hasta 14 mm.
Impresión: Signos de hipertensión pulmonar y cardiomegalia. Las imágenes de engrosamiento septal podrían estar en contexto de hipoinsuflación o de edema. Controlar. Nódulos tiroideos bilaterales que se sugiere evaluar ecográficamente. Espondilosis multisegmentaria.